TOMOGRAFÍA COMPUTADA DE TÓRAX
Antecedentes clínicos de Ca gástrico en control. Se dispone de tomografía computada previa del 26 de octubre del 2018 para comparar. Hallazgos. Tráquea y bronquios de calibre normal, permeables. Persiste nódulo de 3 mm en lóbulo superior derecho (imagen 117) que no ha variado respecto del control previo. No se han agregado nuevas lesiones nodulares pulmonares ni áreas de condensación. No hay evidencias de derrame pleural. Corazón de tamaño normal. Ateromatosis coronaria e hipodensidad apical subendocárdica, sin cambios. Arteria pulmonar de calibre normal. Aorta de calibre normal. Troncos vasculares supraaórticos de calibres conservados. Catéter de quimioterapia subclavio izquierdo con extremo distal en la unión cavo atrial. No se han agregado adenopatías mediastínicas ni lesiones óseas. Presentan múltiples linfonodos periesofágico y cervicales bajos 4 mm, sin cambio de tamaño.
IMPRESIÓN: Pequeño nódulo pulmonar en el lóbulo superior derecho, estable. No hay variaciones significativas respecto del control previo.